TC de tórax
Hallazgos: Vía aérea principal permeable. Cambios post lobectomía media y de un nódulo de aspecto neoplásico descrito en estudio previo en segmento medial. Hiperinsuflación compensatoria de los lóbulos superior e inferior derechos. Persiste la opacidad nodular subpleural del segmento basal anterior del LID de 9mm (Imagen 181), de similar diámetro mayor aunque en este control se asocia a discreta retracción y engrosamiento de los septos adyacentes. Persisten los pequeños nódulos pulmonares bilaterales descritos en estudio previo, sin cambios significativos. Los de mayor tamaño miden 6 mm y se encuentran en los segmentos apical del LSD (imágenes 73 y 74) y uno subpleural basal anterior del LID (imagen 161). No se observa imágenes de condensación. Bandas atelectásicas bilaterales. Engrosamiento pleural focal basal derecho con áreas de densidad líquida y adiposa, de 5 cm en su eje mayor por 12 mm de espesor, que puede corresponder a un pequeño derrame loculado, dado el antecedente quirúrgico. Corazón de tamaño normal. No se observa derrame pericárdico. Grandes vasos mediastínicos de calibre normal, permeables. Ateromatosis aórtica y de vasos supraaórticos, con algunas placas irregulares. No se observa linfonodos mediastínicos ni axilares aumentados de tamaño. Linfonodos paracardíacos bilaterales de hasta 5 mm. Esqueleto torácico sin lesiones destructivas. Foco de enostosis del 2° arco costal derecho. Cambios degenerativos y disminución de altura de cuerpos vertebrales de la columna dorsal. Catéter venoso con extremo distal en vena cava superior. Hernia hiatal por deslizamiento.
Impresión: Opacidad nodular subpleural en el lóbulo inferior derecho, de aspecto sospechoso. Persistencia de otros pequeños nódulos pulmonares bilaterales de naturaleza indeterminada, sin cambios. Resto del estudio sin cambios.